Hallazgos: Tráquea y bronquios principales permeables. En el parénquima pulmonar no visualizo áreas de condensación, signos de compromiso intersticial ni otras alteraciones. No se observa adenopatías mediastínicas. Grandes vasos mediastínicos de calibre normal, permeables. Cámaras cardiacas de tamaño normal. No hay derrame pleural ni pericárdico. No observo alteraciones de esófago torácico.
Impresión: Tomografía computada de tórax sin hallazgos de carácter patológico.